Informe de TC de tórax

Hallazgos:
Vía aérea principal permeable. No se observa focos de condensación ni nódulos pulmonares de morfología sospechosa. Pequeño nódulo poligonal de 6 mm en la língula (imagen 1, 153). Tenues opacidades en vidrio esmerilado subpleurales bibasales, que persisten en adquisición en prono. Superficie pleural lisa, sin derrame. Grandes vasos mediastínicos permeables y de calibre normal. Pequeña calcificación en el origen de arteria subclavia izquierda, no significativa. Corazón de tamaño normal, no se observa derrame pericárdico. Tampoco se identifican adenopatías. Esqueleto torácico sin lesiones de aspecto agresivo. Foco de enostosis vertebral dorsal.

Impresión diagnóstica:
Tenue vidrio esmerilado bibasal, que puede corresponder a enfermedad pulmonar intersticial.